DESCRIPCIÓN DE HALLAZGOS: Tráquea y bronquios principales permeables. No se observa imágenes de condensación. Estabilidad en número y tamaño de los nódulos pulmonares sólidos bilaterales en control. Los de mayor tamaño: de 9 mm en el segmento medial del lóbulo medio (imagen 152), otro de 8 mm en el segmento anterior del lóbulo inferior derecho (imagen 204). A izquierda el nódulo de mayor tamaño se localiza en el segmento basal anteromedial (imagen 235) y mide 6 mm. No se observa derrame pleural. Engrosamientos nodulares pleurales a derecha, sin cambios significativos, el mayor en el aspecto anterior del lóbulo superior derecho de 18 mm. No se han agregado otros engrosamientos pleurales focales. Pericardio sin alteraciones. Corazón con aumento de tamaño de la aurícula izquierda. Grandes vasos mediastínicos de calibre y trayecto conservados. Algunos linfonodos mediastínicos menores de 10 mm. Pequeñas adenopatías periesofágicas inferiores, sin cambios significativos. No se identifica lesiones óseas destructivas evidentes en el esqueleto torácico. Signos de esteatosis hepática.
IMPRESIÓN: Estabilidad en el número y tamaño de los nódulos pulmonares sólidos en control. Engrosamientos pleurales derechos y adenopatías periesofágicas, sin cambios. Resto del estudio sin variación significativa.